Tomografía computada de tórax

Descripción de hallazgos:
Árbol traqueo-bronquial principal permeable. No se observa imágenes de condensación. Pequeños nódulos centrolobulillares, algunos de ellos con configuración en "árbol en brote" en el segmento posterior del lóbulo superior derecho y en el segmento superior del lóbulo inferior derecho. No se observa nódulos sospechosos. Superficie pleural y pericardio sin alteraciones. Corazón de tamaño normal. Grandes vasos mediastínicos de calibre y trayecto conservados. No se identifica linfonodos mediastínicos mayores a 10 mm. No se observa lesiones óseas infiltrativas ni destructivas. Sexto arco costal izquierdo bífido.

Impresión:
Signos de bronquiolitis infecciosa del pulmón derecho.